TC de tórax
Hallazgos: Vía aérea principal permeable, con secreciones en el lumen de la tráquea. Pulmones con adquisición en espiración. Pequeños nódulos pulmonares en el lóbulo medio, el mayor sólido de 6 mm. Derrame pleural bilateral leve, con atelectasia parcial de los lóbulos inferiores y atelectasia del segmento posterior del lóbulo superior derecho. Área de relleno alveolar y atelectasia en el segmento posterior del lóbulo superior derecho. Leve enfisema paraseptal. Grandes vasos mediastínicos con aumento de calibre del tronco arteria pulmonar, mide 31 mm y calcificaciones en la pared de la aorta. Corazón de tamaño normal. Calcificaciones coronarias, no se observa derrame pericárdico. Linfonodos cervicales inferiores izquierdos levemente aumentados de tamaño. No se observa adenopatías mediastínicas. Hernia hiatal con ascenso gástrico al tórax, el cual se encuentra rotado en sentido organoaxial. Sin lesiones óseas de carácter agresivo.
Impresión: Derrame pleural bilateral leve. Foco de relleno alveolar del lóbulo superior derecho. Atelectasias bilaterales. Dilatación de la arteria pulmonar. Ateromatosis aortocoronaria. Hernia hiatal, según lo descrito.